INFORME DE TC DE TÓRAX
HALLAZGOS: Árbol tráqueo-bronquial principal permeable. Grandes vasos mediastínicos de trayecto y calibre normales. Calcificaciones parietales de la aorta. Neumotórax izquierdo. Drenaje pleural con extremo distal en tercio medio y posterior del hemitorax izquierdo. Extensa condensación comprometiendo el lobulo superior izquierdo, con una imagen hipodensa central redondeada de aproximadamente 7 cm de diámetro. Distal a la imagen hipodensa se observa broncograma mucoso lo que indica obstrucción central. El bronquio del segmento anterior del lobulo superior derecho está amputado a nivel de la condensación. En relación a esta condensación se observa un drenaje pigtail , el cual rodea la imagen hipodensa central. Derrame pleural bilateral de predominio a derecha. Linfonodos subaórticos de hasta 12 mm. Corazón de tamaño normal. Quiste tiroideo a derecha. Sonda enteral visible en esófago.
IMPRESIÓN: Condensación del lobulo superior izquierdo, con zona central hipodensa central, que puede corresponder a absceso o lesión neoplásica o ambos. Derrame pleural bilateral. Neumotórax izquierdo residual en tratamiento. Quiste tiroideo derecho.